TC DE TÓRAX
DESCRIPCIÓN DE HALLAZGOS: En el examen limitado por artefacto de movimiento respiratorio. Tráquea y bronquios principales permeables. Disminución de volumen asociado al opacidad homogénea impresiona como atelectasia de segmentos basales de ambos lóbulos inferiores, con bronquios permeables. Opacidad focal nodular de 11 mm en segmento anterior de LSD. Moderado enfisema pulmonar heterogéneo de predominio en lóbulos superiores. Corazón de tamaño normal, calcificación leve del arco aórtico. La arteria pulmonar de calibre límite normal. Sonda enteral por esófago torácico con extremo distal dirigido hacia el abdomen. Vía venosa subclavia derecha con extremo distal en la confluencia con la vena yugular. Numerosos linfonodos mediastínicos, con diámetro inferior a los 10 mm. Derrame pleural laminar bilateral.
IMPRESIÓN: Opacidad focal nodular del lóbulo superior derecho, se sugiere controlar. Atelectasia vs condensación de segmentos basales de lóbulos inferiores. Mínimo derrame pleural. Moderado enfisema pulmonar.